DESCRIPCIÓN DE HALLAZGOS: Árbol traqueo bronquial principal permeable. Tubo traqueal con su extremo distal a 7 cm de la carina. Leve neumotórax derecho. Leve derrame pleural bilateral mayor a izquierda, laminar a derecha. Tubo pleural bilateral, derecho en relación a la cisura mayor, con su extremo distal hacia posterior. E izquierdo con su extremo distal hacia superior y anterior. Atelectasia pasiva bilateral segmentaria de lóbulos inferiores. Sonda enteral con extermo distal dirigido al abdomen. Corazón de tamaño normal. Aorta y vena cava superior permeables, sin lesiones parietales. Múltiples fracturas costales bilaterales, del segundo al décimo arcos a derecha y desde el primer al decimoprimero a izquierda, algunas de ellas en dos segmentos de la misma costilla. Fracturas del aspecto izquierdo del manubrio esternal, cuerpo de la escápula y clavícula izquierdas y del cuerpo vertebral T5.
IMPRESIÓN: Neumotórax derecho, laminar izquierdo. Derrame pleural bilateral mayor a izquierda. Atelectasias basales bilaterales. Múltiples fracturas costales, esternal, clavicular y escapular izquierdas, y el cuerpo vertebral T5.